Informe de TC de tórax
Descripción de hallazgos: Tubo endotraqueal con extremo distal ubicado a 35 mm de la carina. Árbol tráqueo-bronquial principal permeable. Presenta tapón mucoso en bronquio fuente derecho que se extiende hasta segmentos basales del lóbulo inferior derecho y bronquio para el lóbulo superior. Grandes vasos mediastínicos de trayecto y calibre normal. Ateromatosis aórtica y coronaria Condensación en regiones posteriores y basales de ambos lóbulos inferiores, mayor a derecha, a este lado asociado a disminución de volumen. Se identifica nódulo pulmonar de 4 mm ubicado en segmento medial del lóbulo medio. Bandas atelectásicas subsegmentarias basales bilaterales. Leve derrame pleural derecho. No se observa linfonodos mediastínicos aumentados de tamaño. Corazón de tamaño normal. Cambios de aspecto degenerativo en columna dorsal.
Impresión: Tapón mucoso ubicado en bronquio fuente derecho. Condensación-atelectasia de lóbulos inferiores mayor a derecha Ateromatosis aórtica y coronaria.